TC de tórax
Antecedentes clínicos: Cáncer testicular en seguimiento. Última tomografía para comparar de octubre de 2018.
Hallazgos: Vía aérea principal permeable. Secreciones en el lumen de la tráquea. No se observa condensaciones ni nódulos pulmonares. Bandas atelectásicas bilaterales. Superficie pleural lisa, sin derrame. Grandes vasos mediastínicos permeables y de calibre normal. Corazón de tamaño normal. Calcificación en arteria coronaria DA. No se observa derrame pericárdico. Linfonodos mediastínicos normales. Reservorio subcutáneo pectoral derecho, con extremo de catéter en vena cava superior. Sin lesiones óseas de carácter agresivo.
Impresión: Sin evidencias de diseminación torácica. Ateromatosis coronaria.